Informe de TC de tórax
Descripción de hallazgos: Árbol tráqueo-bronquial principal permeable. Estructuras vasculares mediastínicas sin alteraciones, salvo algunas placas ateromatosas en las paredes aórticas. Cámaras cardíacas de tamaño normal. No se observa linfonodos mediastínicos aumentados de tamaño. Calcificaciones en arterias coronarias. Pequeños nódulos calcificados de aspecto benigno en el lóbulo superior derecho. Al menos cuatro nodulos subpleurales menores de 5 mm de diámetro en el lóbulo superior derecho. Dos nodulos menores de 5 mm de diámetro en el lóbulo superior izquierdo. Tres nodulos menores de 5 mm de diámetro en el lóbulo inferior izquierdo. En el segmento superior del lóbulo inferior derecho se observa imágenes lineales de aspecto residual, asociadas a escasas bronquiectasias cilíndricas y varicosas y algunos nódulos calcificados .
Impresión: Ateromatosis cálcica aórtica y coronaria. Lesiones cicatriciales en el segmento superior del lóbulo inferior derecho. Nódulos calcificados de aspecto benigno. Nódulos pulmonares no calcificados subcentimétricos, de naturaleza indeterminada.